TC DE TÓRAX

HALLAZGOS:
Árbol traqueo bronquial principal permeable. Han aparecido algunas opacidades reticulares subpleurales pulmonares bilaterales, de predominio en las bases, asociadas a algunas bandas parenquimatosas y bronquiolectasias insuflados, sin panalización Pequeños nódulos pulmonares calcificados de hasta 2 mm, benignos. No se identifica nódulos pulmonares mayores de 4 mm ni focos de condensación. Superficies pleurales y pericardio sin alteraciones. Corazón de tamaño conservado. Calcificaciones coronarias. Grandes vasos mediastínicos de calibre y trayecto normales. El tronco de la arteria pulmonar mide 24 mm. Ateromatosis cálcica de la aorta. Reservorio de quimioterapia en el plano subcutáneo de la región infraclavicular derecha, con catéter cuyo extremo distal se ubica en vena cava superior. No se identifica linfonodos mediastínicos aumentados de tamaño. Esqueleto torácico sin evidencias de lesiones traumáticas ni destructivas. Pequeños nódulos hipodensos tiroideos.

IMPRESIÓN:
Sin evidencias de metástasis de primario conocido. Signos de enfermedad pulmonar intersticial inicial. Considerar toxicidad por drogas. Ateromatosis aórtica y coronaria.